TC de tórax
Descripción de hallazgos: Se ha instalado una endoprótesis aórtica que cubre parte del cayado aórtico y aorta descendente. Este se inicia a la altura de la arteria carótida común izquierda y cubre el origen de la subclavia izquierda, la cual presenta signos de trombosis proximal hasta el nacimiento de la arteria vertebral. El aneurisma se observa trombosado, y de similar diámetro que en el estudio previo. En los cortes precoces se identifica flujo filiforme que nace en la pared medial e inferior a modo de un endoleak, que determina una pequeña laguna vascular en el espesor del aneurisma descrito. La aorta descendente se observan de aspecto normal. Corazón sin variaciones. Arteria pulmonar parcialmente comprimida por el aneurisma en su rama izquierda. No se observan linfonodos mediastínicos aumentados de tamaño. No se observan colecciones. Tiroidea aumentada de tamaño, sin variaciones. Parénquima pulmonar sin focos de condensación ni nódulos sospechosos. Superficies pleurales normales, sin derrame.
Impresión: Aneurisma sacular del cayado aórtico tratado con endoprótesis. Endoleak tipo III en el cayado aórtico. Trombosis de la región proximal de la arteria subclavia izquierda.